TOMOGRAFÍA COMPUTADA DE TÓRAX
HALLAZGOS: Árbol tráqueo-bronquial principal permeable. Bandas atelectásicas en el LIIl. No se observa derrame pleural en este control. No se observan nódulos pulmonares mayores de 3 mm. Grandes vasos mediastínicos de calibre y trayecto conservado. Corazón de tamaño normal. No se observa linfonodos mediastínicos aumentados de tamaño. No se observan lesiones óseas destructivas. Catéter con reservorio en pared torácica izquierda, con extremo distal en tronco braquiocefálico.
IMPRESIÓN DIAGNÓSTICA: Regresión del derrame pleural derecho.